Tomografía computada de tórax
Antecedentes clínicos: CA de neoplasia gástrica.
Hallazgos: Tráquea y bronquios permeables, de calibre conservado. Engrosamiento bronquial y opacidades nodulares peribronquiales en el segmento posterior del lóbulo superior derecho. No se observan focos de condensación ni nódulos sospechosos. Banda atelectásica basal bilateral mayor izquierdo. Superficies pleurales normales. Grandes vasos del mediastino de trayecto y calibre normal. Placas de calcio en la pared aórtica, troncos supraaórticos y arterias coronarias. Corazón de tamaño normal. No se observan linfonodos hiliares o mediastínicos aumentados de tamaño. No se observan adenopatías supraclaviculares y/o axilares. Cambios degenerativos de columna dorsal.
Impresión diagnóstica: Examen sin hallazgos sugerentes diseminación de su enfermedad del tórax. Cambios inflamatorios bronquiales en el lóbulo superior derecho. Aterosclerosis aórtica y coronaria.